Hallazgos: Árbol tráqueo-bronquial principal permeable. Tubo traqueal con extremo distal en tráquea, a 7 cm de la carina. Grandes vasos mediastínicos de trayecto y calibre normal. Focos de condensación bilateral, con áreas de vidrio esmerilado, de predominio en lóbulos inferiores, sin cavitación. Derrame pleural derecho de moderada cuantía. No se observan linfonodos mediastínicos mayores de 10 mm. Sonda enteral con extremo distal infradiafragmático. Corazón de tamaño normal.
Impresión: Hallazgos compatibles con neumonia multifocal. Derrame pleural derecho.